TOMOGRAFÍA COMPUTADA DE TÓRAX
HALLAZGOS: Tráquea y bronquios principales permeables. Foco periférico de condensación asociado a una banda atelectásica adyacente que compromete segmento basal lateral del lóbulo inferior derecho, defecto de llene a nivel de la bifurcación basal de la rama lobar inferior derecha de la arteria pulmonar, compatible con tromboembolismo. Calibre de la arteria pulmonar dentro de límites normales. Aorta torácica de aspecto normal. Corazón de tamaño normal, con relación de diámetro VD-VI menor a 1. No observo dilatación de las arterias bronquiales ni atenuación pulmonar en mosaico. No observo adenopatías mediastínicas. No hay derrames pleural ni pericárdico.
IMPRESIÓN: Tromboembolismo pulmonar rama lobar inferior derecha asociado a condensación periférica con disminución de volumen en este mismo lóbulo, lo que resulta sugerente de infarto pulmonar en evolución. No hay signos de sobrecarga del ventrículo derecho.